TC de tórax

Hallazgos:
Árbol traqueo bronquial principal permeable. Grandes vasos mediastínicos de trayecto y calibre normal. Se observan múltiples placas de ateroma calcificado en el arco aórtico y en ambas arterias coronarias. Stent en arteria DA. Pulmones bien insuflados. No se observan focos de condensación. Se observa el nódulo de 4 mm en el lóbulo superior izquierdo, sin cambios(img 59). No se observa derrame pleural ni neumotórax. Corazón de tamaño normal. No se observa derrame pericárdico. Linfonodos mediastínicos de tamaño normal. Marcapasos en región pectoral izquierda con electrodos en aurícula y ventrículo derechos.

Impresión:
Control de nódulo pulmonar en lóbulo superior izquierdo, de comportamiento benigno (estable 2 años). Ateromatosis cálcica de la aorta y de arterias coronarias.